HALLAZGOS:
Artefacto por movimiento respiratorio en las regiones basales, que degrada la calidad imagen. Catéter venoso yugular derecho con extremo distal en la vena cava superior. Árbol traqueo-bronquial principal permeable. Engrosamiento difuso de las paredes bronquiales. Moderado a severo enfisema pulmonar paraseptal y centrolobulillar, de predominio en lóbulos superiores, con bulas de hasta 26 mm en los segmentos apical y apicoposterior de los lóbulos superiores derecho e izquierdo, respectivamente. Foco de condensación que compromete los segmentos superior, basal anterior, basal lateral y basal posterior del lóbulo inferior derecho. No se observa nódulos pulmonares mayores de 5 mm. Superficies pleurales y pericardio sin alteraciones, sin derrame. Corazón de tamaño normal. Calcificaciones coronarias. Grandes vasos mediastínicos de trayecto y calibre normales. Ateromatosis cálcica de aorta descendente. Adenopatías mediastínicas prevasculares derechas, paratraqueales bajas, subcarinales y paraesofágicas, la de mayor tamaño de 14 mm paraesofágica derecha. Esqueleto torácico sin lesiones traumáticas ni infiltrativas evidentes.

IMPRESIÓN:
Foco de condensación en el lóbulo inferior derecho, compatible con neumonía. Moderado a severo enfisema pulmonar. Pequeñas adenopatías mediastínicas. Ateromatosis aortocoronaria.